INFORME DE TC DE TÓRAX
HALLAZGOS: Vía aérea principal permeable. No se observan imágenes de condensación. Nódulo sólido subpleural de 6 mm en el segmento superior del lóbulo inferior derecho (imagen de 192), no visible en estudio previo. Superficies pleurales sin alteraciones. Corazón de tamaño normal. Pericardio sin alteraciones. No se observan linfonodos mediastínicos aumentados de tamaño. Hemangioma en cuerpo vertebral de T10, sin cambios. Esqueleto torácico sin evidencias de lesiones infiltrativas.
IMPRESIÓN: Pequeño nódulo pulmonar derecho, de naturaleza indeterminada.